TC de tórax
Hallazgos: En el territorio vascular pulmonar no se observan defectos de llene que sugieran tromboembolismo. El tronco de la arteria pulmonar es de calibre normal, mide 23 mm. Corazón de tamaño normal. La relación ventrículo derecho-ventrículo izquierdo es menor de uno. Aorta torácica de trayecto y calibre conservado. Placas de calcio en el cayado aórtico. Linfonodos hiliares y mediastínicos de tamaño normal. Tráquea y bronquios permeables, de calibre conservado. Bandas atelectásicas subsegmentarias bilaterales. No se observa derrame pleural. No se identifican lesiones óseas. Cambios quirúrgicos de hombro izquierdo.
Impresión diagnóstica: Examen sin hallazgos sugerentes de tromboembolismo pulmonar. Atelectasias subsegmentarias bilaterales.